Descripción de hallazgos:
Examen con buena opacificación de la arteria pulmonar y sus ramas, que presenta artefactos de movimiento que dificultan la interpretación de las imágenes. No se observan defectos de llene en el árbol arterial pulmonar compatibles con trombos. Tronco de la arteria pulmonar de 22 mm de diámetro. Cámaras cardiacas de tamaño conservado, con relación VD/VI < 1. Leve angulación del tercio distal de la arteria subclavia izquierda dado por posición de la extremidad superior izquierda. Resto de los grandes vasos mediastínicos sin alteraciones. No se observan linfonodos mediastínicos aumentados de tamaño. Derrame pleural bilateral, de mayor magnitud a derecha, asociado a atelectasias pasivas bilaterales. Superficie pericárdica sin alteraciones. Árbol traqueo-bronquial principal permeable. Áreas de vidrio esmerilado parcheadas de manera bilateral. Nódulos centrolobulillares bilaterales y pequeñas áreas de ocupación del espacio aéreo de mayor magnitud en el segmento superior del lóbulo inferior derecho. No aprecio imágenes de condensación. Pequeño nódulo calcificado de 2 mm apical derecho. Disminución de altura y acuñamiento anterior de los cuerpos vertebrales de T11 y L1.

Impresión:
Examen sin evidencias de tromboembolismo pulmonar. Nódulos centrolobulillares bilaterales y áreas de ocupación del espacio aéreo del segmento superior del LID, de posible etiología inflamatoria-infecciosa. Áreas de vidrio esmerilado bilateral, inespecíficas. Derrame pleural bilateral mayor derecha asociados a atelectasia pasiva. Fractura por acuñamiento de cuerpos vertebrales T11 y L1.